TC de tórax
Hallazgos: Cánula de traqueostomía bien posicionada. Árbol traqueo-bronquial principal permeable. Sonda enteral cursando por esófago, con extremo distal avanzado al abdomen. Foco de condensación con imagen de cavitación y nivel líquido aéreo en el segmento basal lateral del lóbulo inferior derecho, mide 27 x 22 mm. Se asocia la presencia de otras pequeñas opacidades de morfología nodular y distribución predominante peribronquial en el lóbulo inferior derecho, con un pequeño foco de mayor tamaño en el segmento superior de hasta 22 mm. También se observan otras pequeñas opacidades nodulares de hasta 8 mm en el lóbulo medio y en el segmento anterior del lóbulo superior izquierdo, está última con centro radiolúcido (imagen 97). Incidentalmente en este estudio no dirigido se identifican defectos de llene en el segmento distal de la rama derecha de la arteria pulmonar, con extensión a segmentos del lóbulo superior derecho y en rama de la arteria pulmonar para lóbulo inferior izquierdo, con extensión hacia el segmento basal posterior, este último de localización central. Atelectasias bibasales. No se observa derrame pleural ni pericárdico. Grandes vasos mediastínicos de calibre conservado. Placas ateromatosas hipodensas parcialmente calcificadas en aorta, con una placa hipodensa en el cayado de la aorta de aspecto vulnerable. También se identifican algunas placas hipodensas parcialmente calcificadas en vasos supraaórticos. Corazón de tamaño normal. No se observan signos de sobrecarga ventricular derecha. No se observan linfonodos mediastínicos mayores 10 mm. Esqueleto torácico sin lesiones infiltrativas evidentes.
Impresión: Foco de condensación cavitado en el segmento lateral del lóbulo inferior derecho. Pequeñas opacidades nodulares bilaterales, de predominio en lóbulo inferior derecho de aspecto inflamatorio infeccioso. Signos de tromboembolismo pulmonar bilateral central derecho y segmentario bilateral, algunos de aspecto reciente, sin signos de sobrecarga ventricular derecha. Ateromatosis aórtica y de vasos supraaórticos, con placa de aspecto vulnerable en el cayado aórtico.